TOMOGRAFÍA COMPUTADA DE TÓRAX

HALLAZGOS:
Opacidad focal visible en la radiografía corresponde a un acúmulo de tejido adiposo de morfología nodular adyacente al ventrículo izquierdo, de naturaleza benigna. No se observan focos de condensación ni nódulos sospechosos. Superficies pleurales normales. Grandes vasos del mediastino de trayecto y calibre conservado. Corazón de tamaño normal. No se observan linfonodos hiliares o mediastínicos aumentados de tamaño. Glándula tiroidea difusamente aumentada de tamaño y con nódulos en su espesor. No se definen lesiones óseas.

IMPRESIÓN:
La opacidad focal en el pulmón izquierdo corresponde a un acúmulo de tejido adiposo, de naturaleza benigna. Bocio multinodular.